Tomografía computada de tórax

Descripción de hallazgos:
Tráquea y bronquios principales permeables. Nódulo de 3.7 mm en el segmento basal lateral del lobulo inferior derecho, sin cambios con respecto a examen previo. No se observa aparición de nuevos nódulos. No se observa áreas de condensación ni derrame pleural. Estructuras vasculares mediastínicas de calibre normal. No se observan adenopatías o linfonodos mediastínicos aumentados de tamaño. Lesiones focales hepáticas e hipodensidad esplénica parcialmente evaluable en este estudio.

Impresión:
Pequeño nódulo pulmonar estable en tamaño desde primer control en mayo 2009. Lesiónes focales hepáticas en el lóbulo derecho e hipodensidad esplénica que se sugiere evaluar con TAC de abdomen